Descripción de hallazgos: Examen técnicamente adecuado, con buena opacificación de la arteria pulmonar y sus ramas. Cambios postquirúrgicos de lobectomía inferior derecha. Imagen de trombosis distal en la arteria remanente del lóbulo inferior derecho. No se aprecia extensión ni hallazgos sugerentes de trombos hacia el resto del árbol arterial pulmonar. Tronco de la arteria pulmonar de 31 mm de diámetro, de mayor calibre (previamente medía 26 mm). Cámaras cardiacas de tamaño conservado, con relación VD/VI < 1. No hay signos de sobrecarga ventricular derecho. Ateromatosis aórtica mixta. No se identifica derrame pericárdico. Árbol traqueo-bronquial principal permeable. No se identifican focos de condensación ni nódulos. Atelectasias subsegmentarias del lóbulo medio y del lóbulo inferior derecho. Leve derrame pleural y neumotórax derechos, en contexto postquirúrgico reciente. Derrame pleural laminar izquierdo. Leve neumomediastino que margina la aorta descendente. Signos de neumoperitoneo. Leve enfisema subcutáneo de la pared torácica derecha y región dorsal alta. Mínimo enfisema en el canal raquídeo. Resto del estudio sin cambios.
Impresión diagnóstica: Imagen de trombosis del extremo distal de la arteria remanente para el lóbulo inferior derecho, hallazgo a considerar en contexto de lobectomía inferior derecha. El resto del árbol arterial pulmonar, sin signos de tromboembolismo. Leve dilatación del tronco de la arteria pulmonar. Leve hidroneumotórax derecho y neumomediastino, en contexto postquirúrgico reciente. Derrame pleural laminar izquierdo. Signos de neumoperitoneo. Correlacionar con antecedentes clínicos y quirúrgicos.